Informe de TC de tórax
Antecedentes clínicos, Observación síndrome linfoproliferativo. Hallazgos. Vía aérea central principal permeable. Algunas secreciones traqueales e Imágenes de impactación mucosa de la vía aérea distal, en ambos lóbulos superiores y en segmentos superiores de lóbulos inferiores. Enfisema paraseptal substancial y leve centroacinar de predominio en lóbulos superiores. Bulas apicales biapicales, a derecha alcanzan los 21 mm. No identifico focos de condensación. Pequeñas opacidades nodulares peribronquiales en vidrio esmerilado, con algunas algo agrupadas, ubicadas en la periferia del lóbulo superior derecho, más evidentes en segmentos apical y posterior. Pequeños nódulos pulmonares sólidos de entre 2 y 7 mm, p.ej. nódulo de 2 mm en el segmento apicoposterior del lóbulo superior izquierdo (imagen 87), dos de 3 mm en el segmento anterior del lóbulo superior derecho (imágenes 98 y 137) y uno de mayor tamaño de 7 mm en el segmento basal lateral del lóbulo inferior izquierdo. Corazón de tamaño normal. Superficies pleurales y pericardio sin alteraciones. Aorta torácica de calibre normal, con placas ateromatosas hipodensas en el arco y aorta descendente. Arteria subclavia izquierda aberrante de curso retroesofágico como variante anatómica. Linfonodos mediastínicos e hiliares bilaterales menores de 10 mm. No identifico adenopatías en cadena mamaria interna. Algunos linfonodos axilares bilaterales levemente prominentes, miden hasta 11 mm en su diámetro axial menor y que conservan su hilio graso habitual. Adenopatía cervical baja a izquierda de 11 mm. Esqueleto torácico sin lesiones agresivas evidentes.
Impresión: Pequeñas opacidades nodulares peribronquiales en lóbulo superior derecho, de aspecto inflamatorio infeccioso. Imágenes de impactación mucosa de la vía aérea distal. Moderado enfisema pulmonar. Nódulos pulmonares sólidos de naturaleza indeterminada. Ateromatosis aórtica. Pequeñas adenopatías cervical baja izquierda y axilares bilaterales, inespecíficas.